TC DE TÓRAX

DESCRIPCIÓN DE HALLAZGOS:
Vía aérea principal permeable. Múltiples pequeños focos de vidrio esmerilado periféricos y peribroncovasculares bilaterales, algo mayores a derecha. No se observa derrame pleural. Grandes vasos mediastínicos permeables y de calibre conservado. Placas de ateroma parietales aórticas. Troncos supraaórticos elongados. No se observaron adenopatías. Algunos linfonodos hiliares izquierdos calcificados. Corazón de tamaño normal, no se observa derrame pericárdico. Pequeñas calcificaciones en los velos de la válvula aórtica. Sin lesiones óseas de carácter destructivo.

IMPRESIÓN:
Focos de vidrio esmerilado bilaterales, posiblemente de origen inflamatorio. Ateromatosis aórtica.